TC de tórax
Descripción de hallazgos: Árbol traqueo-bronquial principal permeable. Atelectasia de lóbulo inferior izquierdo y parcial de lóbulo inferior derecho, sin cambios. Nódulo de 25 mm en el segmento basal anteromedial del LII, con focos de contenido adiposo en su espesor, sin cambios desde el año 2013. Aparición de tenues opacidades parchadas en vidrio esmerilado en segmento anterior LSI, língula y lóbulo medio. Imagen quística de 8 mm en LSD, sin cambios. Disminución significativa del engrosamiento septal. Derrame pleural bilateral leve, de mayor cuantía, especialmente a derecha. Pericardio sin alteraciones. Cámaras cardiacas aumentadas de tamaño, a expensas de cavidades izquierdas. Tronco de la arteria pulmonar de 37 mm de diámetro. Resto de los grandes vasos mediastínicos de trayecto y calibre normales. Ateromatosis aórtica y de arterias coronarias. Adenopatías mediastínicas de hasta 16 mm paratraqueal derecha, de menor tamaño. Esqueleto torácico sin lesiones traumáticas ni infiltrativas evidentes. Tubo traqueal a 40 mm de la carina. Catéter central derecho con extremo en vena cava superior. Catéter central izquierdo con extremo en vena subclavia. Sonda enteral con extremo avanzado en abdomen. En imágenes de abdomen se observa una imagen quística de 12 mm en el lóbulo hepático izquierdo y un nódulo suprarrenal izquierdo de 34 mm, sin cambios.
Impresión: Aparición de tenues opacidades en vidrio esmerilado, inespecíficas, posiblemente inflamatorias. Signos de edema pulmonar, de menor cuantía. Derrame pleural leve bilateral, de mayor cuantía. Atelectasia de lóbulos inferiores, sin cambios significativos. Adenopatías mediastínicas, de menor tamaño. Nódulo pulmonar izquierdo, que impresiona corresponder a un hamartoma. Nódulo suprarrenal izquierdo. Resto del examen sin cambios significativos que consignar.